TOMOGRAFÍA COMPUTADA DE TÓRAX
ANTECEDENTES CLÍNICOS: Sepsis de foco no precisado.
DESCRIPCIÓN DE HALLAZGOS: Tráquea y bronquios permeables. Derrame pleural bilateral leve con densidad en rango líquido, sin signos de tabicación. Atelectasia pasiva en los lóbulos inferiores, asociado al derrame. Aorta torácica y arteria pulmonar de calibre conservado. Corazón de tamaño normal. Vía venosa con extremo en tronco venoso braquiocefálico izquierdo. No se observan adenopatías cervicales inferiores o axilares. Cambios quirúrgicos en columna dorsal con canastilla intersomático, barras de fijación y tornillos transpediculares. Aumento de partes blandas adyacente al sitio operatorio y gas a este nivel, que impresionan corresponder a cambios quirúrgicos. No se observan evidentes colecciones. No hay signos de un proceso óseo destructivo.
IMPRESIÓN: Leve derrame pleural bilateral y atelectasia en los lóbulos inferiores asociado al derrame. Aumento de volumen de partes blandas y gas en el sitio de cirugía de columna dorsal, que impresionan en el contexto cambios postquirúrgicos. No se observan evidentes colecciones.